TC de tórax
Antecedentes: Neoplasia testicular. Control. Se compara con tomografía de septiembre de 2014.
Descripción de hallazgos: Tráquea y bronquios permeables. No se observan focos de condensación ni nódulos mayores de 3 mm. Se ha resuelto los nódulos que se observan previamente, inclusive un nódulo de mayor tamaño en el lóbulo superior derecho que medía 4 mm. También se ha resuelto un engrosamiento nodular en la superficie diafragmática izquierda. Cisura ácigos como variante. Superficies pleurales normales. Aorta torácica y arteria pulmonar de calibre conservado. Corazón de tamaño normal. Linfonodos mediastínicos e hiliares de tamaño normal. No se observan adenopatías retrocrurales en este control. Estructura ósea sin lesiones destructivas o infiltrativas.
Impresión diagnóstica: Examen sin hallazgos sugerentes de diseminación en el tórax en este estudio.